Informe de TC de tórax

Hallazgos:
Al comparar con estudio anterior han disminuido de tamaño los nódulos pulmonares descritos en estudio anterior. El de mayor tamaño a derecha ubicado en el lóbulo inferior mide 10 mm y medía 17 mm. Se asocia a otras imágenes nodulares adyacentes que son tenuemente visibles en este control. También han disminuido los nódulos en el pulmón izquierdo, el mayor de ellos que se observaba en el segmento basal posterior que mide 10 mm y medía 20 mm. No han aparecido otros nódulos. Granulomas calcificados bilaterales. No se observan focos de condensación. Superficies pleurales normales. Grandes vasos de trayecto y calibre conservado. Placas de ateroma calcificada en la pared aórtica y en arterias coronarias. Corazón sin cambios. No se observan adenopatías hiliares o mediastínicas. Nódulos tiroideos bilaterales, sin variaciones.

Impresión diagnóstica:
Disminución de tamaño de nódulos pulmonares bilaterales en control.